TC DE TÓRAX
DESCRIPCIÓN DE HALLAZGOS: Reservorio de catéter de quimioterapia en hemitórax superior izquierdo. Tráquea principal y bronquios fuentes permeables, de calibre normal. Nódulo pulmonar basal derecho de mayor tamaño respecto a examen previo, midiendo actualmente 2.3 cm (en el examen anterior medía 1.9 cm). Nódulo pulmonar basal izquierdo actualmente mide 2.5 cm ( media hasta 2.3 cm). El resto de los nódulos pulmonares ha presentado una leve progresión en su tamaño. En el presente examen ha desaparecido pequeña opacidad basal izquierda. Patrón reticular fino subcortical bilateral de ambos pulmones de similar cuantía que en examen previo, de carácter inespecífico. Las adenopatías hiliares y mediastínicas permanecen de similar tamaño. No se observa derrame pleural.. No se observan signos de neumotórax. Corazón de tamaño normal.
IMPRESIÓN: Control de implantes pulmonares secundarios, que con respecto a último examen han presentado una leve progresión en su tamaño. Adenopatías mediastínicas sin cambios. En el presente estudio han desaparecido las opacidades a nivel basal izquierdo y lóbulo medio.